DESCRIPCIÓN DE HALLAZGOS:
Artefacto de movimiento respiratorio y adquisición en espiración, lo que limita la interpretación del examen. Árbol traqueo-bronquial principal permeable. Tubo endotraqueal en posición alta, con extremo distal a 80 mm de la carina. Dilataciones bronquiales cilíndricas y quísticas bilaterales. Atelectasia parcial de los lóbulos inferiores y en los segmentos posteriores de los lóbulos superiores, sin imágenes de condensación ni nódulos. Leve engrosamiento septal liso pulmonar bilateral, con algunas opacidades en vidrio esmerilado perihiliares. Derrame pleural moderado bilateral, mayor a derecha, sin signos de loculación. Pericardio sin alteraciones. Corazón de tamaño normal. Calcificaciones coronarias. Tronco de la arteria pulmonar de tamaño normal. Aorta de calibre normal, con algunas placas ateromatosas. Catéter yugular derecho con extremo distal en vena cava superior. No se observan linfonodos aumentados de tamaño. Engrosamiento parietal del tercio distal del esófago torácico y varices esofágicas, destacando un vaso tortuoso y dilatado que va desde la pared lateral izquierda del esófago distal a la vena pulmonar inferior izquierda. Esqueleto torácico sin lesiones traumáticas ni destructivas. Tiroides pequeña, con nódulos hipodensos bilaterales.

IMPRESIÓN:
Derrame pleural bilateral moderado, sin signos de loculación. Signos de edema pulmonar. Varices esofágicas, con aparente trayecto varicoso entre esófago distal y vena pulmonar inferior izquierda. Ateromatosis aórtica y coronaria. Nódulos tiroideos. Tubo traqueal en posición alta.